TC DE TÓRAX
HALLAZGOS: Raíz aórtica de morfología tricúspide, y calibre normal, presentando diámetros aproximados de 25 mm. el anillo, 30 mm. la porción sinusal y 27 mm. la aorta ascendente tubular. Arco aórtico de calibre conservado al igual que la aorta descendente. No hay evidencias de disección aórtica, hematoma intramural ni úlcera penetrante. Origen anómalo de la arteria coronaria derecha, la que origina desde la aorta ascendente tubular en su aspecto antero-lateral izquierdo, para posteriormente seguir su trayecto habitual, la arteria coronaria izquierda tiene origen desde el seno de Valsalva izquierdo, trayectos proximales de arterias coronarias permeables. Corazón de tamaño conservado. Arteria pulmonar de calibre normal, permeables en los segmentos proximales. Pulmones adecuadamente insuflados, pequeño foco de relleno alveolar basal posterior izquierdo. Timo de tamaño normal para la edad, no hay adenopatías o masas mediastínicas.
IMPRESIÓN DIAGNÓSTICA: Estudio sin evidencia de síndrome aórtico agudo. Origen anómalo de la arteria coronaria derecha desde la aorta ascendente tubular, sin significación hemodinámica.